TC de tórax

Descripción de hallazgos:
Árbol tráqueo-bronquial principal permeable. Grandes vasos mediastínicos de trayecto y calibre normal. La aorta ascendente mide 37 mm, la descendente 28 mm y el tronco de la arteria pulmonar 30 mm. Pulmones bien insuflados, sin imágenes de condensación. Pequeños nódulos pulmonares, el mayor en el segmento basal posterior del lóbulo inferior derecho de 4 mm, otro de 3 mm en el basal lateral derecho, se presentan en estrecha relación a los trayectos bronquiales. No se observa derrame pleural. No se observa linfonodos mediastínicos aumentados de tamaño. Corazón de tamaño normal. Calcificación de placas ateromatosas aórticas. Esófago toráxico sin evidentes dilatación ni engrosamiento.

Impresión:
Pequeños nódulos pulmonares de naturaleza indeterminada, podrían corresponder a impactaciones mucosas bronquiales. Ateromatosis aórtica calcificada.